TC de tórax
Hallazgos: Vía aérea principal permeable. No se observa focos de condensación ni nódulos pulmonares. No se observa derrame pleural. Grandes vasos mediastínicos permeables y de calibre normal. Corazón de tamaño normal. No se observa derrame pericárdico. Tampoco se identificaron adenopatías según criterio de tamaño. Lesión ovalada con densidad tejido adiposo en el receso costovertebral izquierdo, aparentemente hernia diafragmática posterior. No se observan lesiones óseas de carácter agresivo.
Impresión: Sin evidencia de diseminación torácica.